TC DE TÓRAX

HALLAZGOS:
Árbol tráqueo-bronquial principal permeable. Grandes vasos mediastínicos de trayecto y calibre normal. Corazón de tamaño normal. Pulmones poco insuflados, con atelectasias planas en las bases. Opacidad alargada de 15 mm en segmento apicoposterior del LSI, compatible con broncocele. Pequeñas bronquiectasias en segmento medial del lóbulo medio y lingula. No se observa derrame pleural. No se observa linfonodos mediastínicos aumentados de tamaño. Pectum excavatum.

IMPRESIÓN:
Pequeñas atelectasias en lóbulo medio y língula. Broncocele LSI.